TC de tórax
Hallazgos: Árbol tráqueo-bronquial principal permeable. Nódulo traqueal posterior, que puede corresponder a secreciones. No se observa imágenes de condensación. Nódulo sólido de 4 mm en el segmento apical del LSD (imagen 72), sin cambios. Imagen quística pulmonar de 14 mm en el LSD, sin cambios. Superficies pleurales y pericárdica sin alteraciones. Cámaras cardíacas de tamaño conservado, en particular, en esta exploración la relación VD/VI es menor de 1. Dispositivo de cierre de ductus, bien posicionado. Tronco de la arteria pulmonar de calibre normal. Dilatación de la aorta descendente en su porción proximal, mide 41 mm, sin cambios. Placas de ateroma parcialmente calcificadas en el arco aórtico. No se observa linfonodos hiliares ni mediastínicos aumentados de tamaño. Esqueleto torácico sin alteraciones significativas.
Impresión diagnóstica: Pequeño nódulo pulmonar derecho sin cambios respecto a estudio previo. Dilatación de aorta descendente proximal, sin cambios.